TOMOGRAFÍA COMPUTADA DE TÓRAX

HALLAZGOS:
Árbol tráqueo-bronquial principal permeable. Pulmones sin imágenes de condensación. Pequeños nódulos de 2 y 3 mm, este último subpleural en el lóbulo medio. Grandes vasos mediastínicos de trayecto normal. El tronco de la arteria pulmonar mide 26 mm y el tronco de la aorta ascendente mide 38 mm. Aorta descendente y troncos supraaórticos con calcificaciones parietales marginales. No se observa derrame pleural. No se observa linfonodos mediastínicos aumentados de tamaño. Corazón de tamaño normal. Imagen nodular hipodensa en lóbulo tiroideo izquierdo de 4 mm.

IMPRESIÓN DIAGNÓSTICA:
Pequeños nódulos pulmonares en lóbulo medio, de naturaleza indeterminada. Ateromatosis aórtica y de troncos supraaórticos. Pequeño nódulo tiroideo izquierdo.